Hallazgos: Vía aérea principal permeable. Engrosamiento difuso de las paredes bronquiales. Han aparecido numerosos pequeños focos nodulares en vidrio esmerilado y de relleno alveolar, estos últimos marginados por vidrio en lóbulo superior derecho, de distribución predominante peribronquial. La masa del segmento medial del lóbulo medio, mide 39 mm versus 37 mm en estudio previo (imagen 200). Masa en el segmento basal posterior del lóbulo inferior derecho mide 30 mm versus 29 mm en estudio previo (imagen 270) . El nódulo alargado en el segmento superior del lóbulo inferior derecho de 14 mm (imagen 162), no muestra cambios. También persisten sin cambios algunas opacidades nodulares en vidrio esmerilado bilaterales y otras lesiones quísticas. Leve enfisema pulmonar centrolobulillar y mínimo paraseptal. No se observa derrame pleural. Pericardio sin alteraciones. Grandes vasos mediastínicos de calibre y trayecto conservados. Placas de ateroma predominantemente hipodensas en aorta descendente. Placas ateromatosas calcificadas en vasos supraaórticos. Corazón de tamaño normal. Calcificaciones coronarias. No se observa linfonodos mediastínicos mayores de 10 mm. Adenopatías retropectorales y axilar izquierda de 12 mm, sin cambios. Pequeños linfonodos paraesofágicos de hasta 7 mm. Esqueleto torácico sin lesiones destructivas evidentes. Resto del estudio sin cambios.
Impresión: Han aparecido numerosos pequeñas focos de relleno alveolar y en vidrio esmerilado en el lóbulo superior derecho, que impresionan ser como primera posibilidad de origen inflamatorio infeccioso. Considerar germen atípico dado sus características. Masas pulmonares que han aumentado discretamente de tamaño. Adenopatías retropectorales y axilar izquierda, sin cambios. Leve enfisema pulmonar. Ateromatosis aortocoronaria y de vasos supraaórticos.